TC de tórax
Hallazgos: Árbol tráqueo-bronquial principal permeable. Grandes vasos mediastínicos de trayecto y calibre normal. Pulmones bien insuflados, sin imágenes de condensación ni nódulos. No se observa derrame pleural. No se observa linfonodos mediastínicos aumentados de tamaño. Corazón de tamaño normal. En el aspecto anterior del quinto arco costal izquierdo, se observa aumento de volumen óseo localizado, dependiente de la cortical anterior, corticado, sin reacción perióstica ni compromiso de partes blandas adyacentes, compatible con osteocondroma.
Impresión: Osteocondroma sesil del quinto arco anterior izquierdo.